TOMOGRAFÍA COMPUTADA DE TÓRAX

HALLAZGOS:
Se obtiene contraste adecuado de la arteria pulmonar y sus ramas. El tronco de la arteria pulmonar se observa de calibre normal No se observa defectos de llene sugerentes de trombos. Bandas atelectásicas en las bases pulmonares. Cámaras cardíacas de tamaño normal. Relación ventrículo derecho - ventrículo menor a 1.

IMPRESIÓN:
Examen negativo para tromboembolismo pulmonar.